TC de tórax
Hallazgos: Árbol traqueo bronquial principal permeable. Signos de impactación mucosa del bronquio para el segmento inferior de la língula asociado a atelectasia subsegmentaria. No se observan focos de condensación. Nódulo peribronquial de 9 mm en LSD (IMG 70). Nódulos de 2 y 3 mm en segmento basal posterior y anterior del lóbulo inferior derecho respectivamente (IMG 124 y 120). Moderado enfisema centrolobulillar de predominio de lóbulos superiores. No se observa derrame pleural. Pericardio sin alteraciones. Corazón de tamaño normal. Grandes vasos mediastínicos de calibre y trayecto normales. Calcificaciones parietales aórticas. No se observan linfonodos mediastínicos aumentados de tamaño. Nódulo tiroideo de 7 mm. Esqueleto torácico sin lesiones óseas traumáticas ni de aspecto agresivo Masa exofítica de riñón izquierdo, con realce heterogéneo, parcialmente visualizada en cortes de abdomen y superior.
Impresión: Nódulos pulmonares, en el contexto son sugerentes de implantes. Masa renal izquierda concordante con el diagnóstico de referencia. Enfisema pulmonar. Ateromatosis aórtica. Nódulo tiroideo.